Tomografía computada de tórax
Hallazgos: Examen técnicamente adecuado, con buena opacificación de la arteria pulmonar y sus ramas. No se observa defecto de llenado sugerente de trombos. Tronco de la arteria pulmonar mide 25 mm. Aorta torácica de calibre normal. Cámaras cardíacas de tamaño conservado, con adecuada relación ventricular. Calcificación coronaria. Pericardio fino. Superficies pleurales sin alteraciones. Adenopatías paratraqueales superiores derechas de hasta 11 mm. Pequeña adenopatía epipericárdica derecha de 8 mm. Vía aérea distal permeable. Bandas atelectásicas y retículo subpleural bibasal, aspecto hipoventilatorio. No se observan focos de condensación ni nódulos sospechosos. Pequeño nódulo calcificado subpleural basal posterior derecho 4 mm, benigno. Tampoco se identifica lesiones óseas de aspecto agresivo.
Impresión diagnóstica: Sin evidencia de tromboembolismo pulmonar. Pequeñas adenopatías mediastínicas, inespecíficas. Ateromatosis coronaria.